Hallazgos: Árbol traqueo bronquial principal permeable, con pared traqueal posterior cóncava, compatible con hipoinsuflación. En relación a la bifurcación del bronquio intermedio se observa una imagen nodular de 5 mm, que pudiese corresponder a una secreción. Focos de condensación y broncograma aéreo, asociado a disminución de volumen en ambos lóbulos inferiores, con mayor compromiso a izquierda. Leve derrame pleural laminar a derecha y de leve mayor cuantía a izquierda. Ascenso del hemidiafragma derecho. Corazón levemente aumentado de tamaño. Leve derrame pericárdico. Grandes vasos mediastínicos de tamaño normal, la aorta ascendente mide 34 mm y el tronco de la arteria pulmonar 22 mm. Ateromatosis cálcica parietal del arco aórtico y de la aorta descendente. No se observan linfonodos mediastínicos mayores de 10 mm. Nódulo tiroideo hipodenso homogéneo en el lóbulo izquierdo y de 16 mm. Catéter venoso central con extremo distal en vena cava superior. Esófago no distendido, con sonda enteral en su interior, con extremo distal en fondo gástrico.
Impresión diagnóstica: Atelectasias en ambos lóbulos inferiores, mayor a izquierda. Leve derrame pleural de predominio izquierdo. Leve derrame pericárdico. Nódulo tiroideo izquierdo. Ateromatosis cálcica aórtica.